Informe de TC de tórax

Descripción de hallazgos:
Tráquea y bronquios principales permeables, de calibre normal. Pulmones adecuadamente insuflados. Múltiples focos en vidrio esmerilado redondeados, periféricos y bilaterales, con predominio basal mayores a derecha. El compromiso se extiende por 11 segmentos pulmonares afectados parcialmente. Sin nódulos, derrame pleural ni neumotórax. No se observa linfonodos mediastínicos mayores de 10 mm. Corazón de tamaño normal. Sin derrame pericárdico. Grandes vasos mediastínicos de trayecto y calibre normal. Esqueleto torácico sin lesiones infiltrativas ni traumáticas evidentes.

Impresión:
Los hallazgos descritos son compatibles con neumonía por covid.